Hallazgos: Vía aérea principal permeable. Atelectasias subsegmentarias bibasales. No se identifica focos de condensación ni nódulos pulmonares mayores de 6 mm. Superficies pleurales y pericardio sin alteraciones. Corazón de tamaño normal. Grandes vasos mediastínicos de calibre normal. No se observan linfonodos mediastínicos aumentados de tamaño. Esqueleto torácico sin lesiones traumáticas ni infiltrativas evidentes. Pequeña hernia diafragmática posterior derecha, con contenido adiposo, sin signos de complicación.
Impresión: Atelectasias subsegmentarias bibasales. Pequeña hernia diafragmática posterior derecha, sin signos de complicación.